Informe de TC de tórax

Antecedentes:
Perforación de víscera hueca, shock séptico severo.

Descripción de hallazgos:
Vía aérea principal permeable. Tubo traqueal en posición baja, insinuado en bronquio fuente derecho. No se observa focos de condensación. Fino retículo subpleural de predominio en los lóbulos inferiores, asociado a tenue vidrio esmerilado y engrosamiento septal, sin panalización, con escasas bronquiolectasias por tracción. Leve enfisema centrolobulillar. No se observa nódulos sospechosos. Algunos nódulos calcificados bilaterales, benignos. Derrame pleural laminar izquierdo. Grandes vasos mediastínicos permeables. Aumento de calibre de la aorta ascendente hasta 44 mm. Calcificaciones parietales aórticas y en troncos supraaórticos. Corazón aumentado de tamaño, con crecimiento de la aurícula izquierda. Calcificaciones coronarias y en el plano valvular aórtico. Leve cantidad de líquido pericárdico. No se observa adenopatías mediastínicas. Linfonodo subcarinal calcificado. Tiroides heterogénea, nodular. Esqueleto torácico sin lesiones destructivas.

Impresión:
Signos de enfermedad pulmonar difusa, con escasos elementos de fibrosis. Leve enfisema pulmonar. Dilatación de aorta ascendente. Ateromatosis aortocoronaria. Tubo traqueal en posición baja. Bocio nodular. Cardiomegalia.